TOMOGRAFÍA COMPUTADA DE TÓRAX

HALLAZGOS:
Árbol traqueo-bronquial principal permeable. Pulmones hipoinsuflados. Se observa focos de condensación atelectásica que ocupa en LID, Lóbulo medio y segmento lingular, asociado a opacidad nodulares centrolobulillares en lóbulo inferior izquierdo. Pequeñas bandas de aspecto atelectásico subsegmentarias basales izquierdas. Se observan algunas bulas subpleurales, en segmento lingular, segmento superior del LII y segmento apical derecho, de hasta 18 mm. Superficies pleurales y pericardio sin alteraciones. Corazón de tamaño normal. Aumento del diámetro del tronco de la arteria pulmonar, mide 31 mm. Resto de los grandes vasos mediastínicos de trayecto y calibre normales. No se observan linfonodos mediastínicos aumentados de tamaño. Ascenso del hemidiafragma derecho.

IMPRESIÓN DIAGNÓSTICA:
Focos de condensación atelectásica en lóbulo inferior derecho y segmento lingular, asociado a opacidades nodulares centrolobulillares basales izquierdas, que pueden estar en contexto de un proceso inflamatorio-infeccioso. Bulas subpleurales bilaterales. Signos de hipertensión pulmonar. Ascenso del hemidiafragma derecho.